Tomografía computada de tórax

Hallazgos:
Tráquea y bronquios permeables. Secreciones bronquiales. Parénquima pulmonar de estructura normal, sin focos de condensación. Nódulo de 9 mm en el segmento ápico-posterior del lóbulo superior izquierdo. Leve derrame pleural derecho y condensación atelectásica en el segmento basal posterior. Grandes vasos de trayecto y calibre conservado. Placas de ateroma calcificada en la pared aórtica y en arterias coronarias. Corazón de tamaño normal. Pericardio sin alteraciones. Adenopatías mediastínicas en las regiones superiores paratraqueales bilaterales, paraaórticas, ventana aortopulmonar y subcarinal. Adenopatías hiliares bilaterales de mayor tamaño a izquierda donde se asocian a disminución de calibre de arteria para el lóbulo superior izquierdo. Adenopatías en la cadena mamaria derecha en la región superior. Glándula tiroides aumentada de tamaño en el lóbulo derecho con extensión hacia el mediastino superior. Adenopatías cervicales inferiores, de mayor tamaño a derecha, de hasta 2,2 cm de diámetro. Lesiones óseas de aspecto secundario, la mayor de ellas en el cuerpo esternal de 3,6 cm de diámetro.

Impresión:
Pequeño nódulo pulmonar en el lóbulo superior izquierdo, de naturaleza indeterminada, que podría corresponder a un implante secundario. Adenopatías mediastínicas, hiliares y cervicales inferiores. Implantes óseos secundarios. Leve derrame pleural derecho y condensación atelectásica basal posterior.